Hallazgos: Examen limitado por artefacto de movimiento respiratorio y estudio en espiración. Tráquea y bronquios fuentes permeables. Foco de condensación que comprometen parte de los lóbulos inferiores, lingula y lóbulo medio. Leve derrame pleural bilateral, algo mayor a derecha, de menor cuantía que en Angiotac reciente. No se observa neumotórax. Aorta torácica de calibre conservado, con algunas placas de ateroma parietales calcificadas. El tronco de la arteria pulmonar mide 30 mm. Corazón de tamaño conservado. Leve cantidad de líquido pericárdico. Linfonodos mediastínicos de tamaño normal. Aumento de tamaño normal de la tiroides, con algunas imágenes nodulares hipodensas en su parénquima. Alteración difusa de la estructura del esqueleto torácico con áreas líticas y otras escleróticas y algunas fracturas costales bilaterales de aspecto antiguo y aplastamientos vertebrales múltiples. Nódulo sólido adyacente al cuarto arco costal posterior derecho de aproximadamente 20 mm.
Impresión: Condensación y atelectasia parcial de los lóbulos inferiores, língula y lóbulo medio. Leve derrame pleural bilateral. Leve derrame pericárdico. Ateromatosis cálcica aórtica. Alteración difusa del esqueleto torácico con fracturas costales y vertebrales, compatibles con diagnóstico de referencia.